Informe de TC de tórax

Hallazgos:
Árbol tráqueo-bronquial principal permeable. Grandes vasos mediastínicos de calibre conservado. No se identifican focos de condensación ni nódulos pulmonares sospechosos. Nódulo de 4 mm en el lóbulo medio. Nódulo de 3 mm en el LID, periférico. Pequeño granuloma en el LSD. Superficies pleurales sin alteraciones. No se observa adenopatías mediastínicas. Corazón de tamaño normal. Algunas placas calcificadas de ateromatosis aórtica. Lesión lítica de aspecto no agresivo y bordes geográficos de 22 mm, ubicada en la sexta costilla derecha a nivel de la línea axilar media.

Impresión diagnóstica:
Pequeños nódulos pulmonares de naturaleza indeterminada, con mayor probabilidad benignos. Lesión ósea de aspecto no agresivo en sexta costilla derecha.